TC DE TÓRAX
HALLAZGOS: Árbol traqueo-bronquial principal permeable. Pequeño traqueocele posterolateral derecho. No se observan focos de condensación. Los múltiples nódulos pulmonares de distribución aleatoria, de aproximadamente 3-7 mm, algunos de ellos cavitados, no presentan variaciones significativas en número o tamaño respecto al estudio previo. El nódulo sólido de mayor tamaño, ubicado en el segmento basal lateral del lóbulo inferior izquierdo, ha disminuido de tamaño, mide 25 x 10 mm (antes 26x15 mm). Superficies pleurales y pericardio sin alteraciones. Corazón de tamaño normal. Grandes vasos mediastínicos de trayecto y calibre conservado. Reservorio de quimioterapia en pectoral derecho con extremo distal del catéter en vena cava superior. No se observan linfonodos aumentados de tamaño. Esqueleto torácico sin lesiones óseas traumáticas ni infiltrativas evidentes.
IMPRESIÓN: Disminución de tamaño del nódulo pulmonar más grande del LII. Resto de los múltiples nódulos pulmonares bilaterales sin variaciones significativas.